Hallazgos: Han reducido su tamaño los conglomerados adenopáticos cervicales, supraclaviculares y mediastínicos e hiliares derechos. Actualmente todos muestran leve menor tamaño respecto a control previo, a modo de ejemplo, el conglomerado adenopático prevascular mide 10 mm (previamente 12 mm) y el conglomerado subcarinal mide actualmente 18 mm (previamente 22 mm). Árbol traqueo-bronquial principal permeable. Pulmones sin imágenes de condensación ni nódulos sospechosos. Atelectasias subsegmentarias bibasales, de mayor magnitud. Superficies pleurales y pericárdica sin alteraciones. Corazón de tamaño normal. Grandes vasos mediastínicos de trayecto y calibre normales. Esqueleto torácico sin lesiones traumáticas ni infiltrativas evidentes.
Impresión: Disminución de tamaño del compromiso adenopático cervical, mediastínico e hiliar derecho descrito en estudios anteriores. Resto del examen sin cambios significativos.